Hallazgos:
Árbol traqueo-bronquial principales permeables. Leve engrosamiento bronquial difuso. No se observan imágenes de condensación. Escasas opacidades pleuro apicales izquierdas, de aspecto residual. Nódulo sólido de 8 mm y de contornos irregulares en lóbulo superior derecho (imagen 91). Opacidad nodular en vidrio esmerilado de 12 mm, en segmento basal posterior del lóbulo inferior izquierdo (imagen 179) con algunas imágenes puntiformes en su interior. Pequeño nódulo pulmonar de 4 mm basal izquierdo (imagen 168). Bandas atelectásicas bibasales. Pericardio sin alteraciones. No se observa derrame pleural. Grandes vasos mediastínicos de calibre conservado. Placas ateromatosas calcificadas en arco de la aorta, aorta ascendente y vasos supraaórticos. Carótidas comunes y arteria subclavia derecha de trayecto tortuoso. Corazón de tamaño normal. Calcificaciones en vasos coronarios y en plano valvular aórtico. Linfonodo paratraqueal derecho de 10 mm, con calcificación puntiforme. Algunos llinfonodos axilares izquierdos de morfología redondeada y pequeño linfonodo retropectoral izquierdo de 6 mm. Linfonodos retrocrurales de hasta 6 mm. Numerosas lesiones escleróticas de aspecto agresivo en esternón, en cuerpos y elementos posteriores de múltiples vértebras dorsales y cervicales, en ambas clavículas y en arcos costales bilaterales. Hundimiento de la plataforma superior del cuerpo vertebral de T12, la cual muestra también lesiones escleróticas de similares características. Fracturas costales bilaterales, solo identificando signos de consolidación antigua en fracturas de los arcos costales de T7 y T9 derechos. Masa mamaria izquierda de morfología irregular y contornos espiculados, con algunas pequeñas calcificaciones en su espesor, la cual impresiona respetar el plano muscular pectoral. Mide aproximadamente 41 x 31 x 30 mm.

Impresión:
Masa mamaria izquierda de aspecto neoplásico. Nódulo pulmonar sólido en lóbulo superior izquierdo y nódulo en vidrio esmerilado en el lóbulo inferior izquierdo, de naturaleza indeterminada. Numerosas lesiones líticas en esqueleto torácico axial y periférico, con el aspecto de implantes secundarios. Fracturas costales bilaterales y en plataforma superior de cuerpo vertebral de T12, posiblemente en el contexto de fracturas en hueso patológico. Ateromatosis aortocoronaria y de vasos supraaórticos.